Informe de TC de tórax

Antecedentes clínicos de densidad de Ca de vesícula. Tráquea y bronquios de calibre normal, permeables. Bandas atelectásicas subsegmentarias en lóbulo medio y segmento basal posterior ambos lóbulos inferiores, mayor a derecha. Pequeño nódulo subpleural de 2 mm en segmento posterior del lóbulo superior derecho con áreas densas que probablemente corresponda a granuloma. No hay evidencias de derrame pleural. Arteria pulmonar de calibre conservado. Aorta de calibre y trayecto normales. Vena cava superior y tronco vasculares supraaórticos de calibres conservados. No se visualizan adenopatías en mediastino. Tendinopatía cálcica periarticular en ambos hombros.

Impresión:
Control Ca de vesícula en etapificación. Examen sin evidencias diseminación torácica de enfermedad de base. Bandas atelectásicas en lóbulo medio y en ambos lóbulos inferiores, mayor a derecha.